Informe de TC de tórax

Hallazgos:
Árbol traqueo-bronquial principal permeable. Foco de condensación basal izquierdo y de menor extensión a nivel basal derecho, asociado a focos de relleno alveolar parcheados en el LID y algunas opacidades en vidrio esmerilado peribroncovasculares en los lóbulos superiores y la língula. Banda atelectásica basal derecha. Leve enfisema paraseptal en ambos ápices. Superficies pleurales y pericardio sin alteraciones. No se observa derrame pleural. Dilatación de la región apical del VI asociado a adelgazamiento parietal, posiblemente de origen secuelar isquémico. Ateromatosis cálcica de arterias coronarias. Grandes vasos mediastínicos de trayecto y calibre normales. No se observan linfonodos mediastínicos aumentados de tamaño. Linfonodos hiliares bilaterales de hasta 11 mm. Esqueleto torácico sin lesiones traumáticas ni infiltrativas evidentes. Catéter central derecho con extremo distal en vena cava superior.

Impresión:
Condensaciones bibasales, mayor izquierda y opacidades de relleno alveolar y en vidrio esmerilado multifocales, según lo descrito. Como primera posibilidad considerar etiología infecciosa. Enfisema pulmonar leve. Adenopatías hiliares. Ateromatosis cálcica de arterias coronarias.